Descripción de hallazgos: Árbol traqueo-bronquial principal permeable. Fenómenos de hipoventilación en el aspecto posterior de los lóbulos inferiores. Pequeñas opacidades parenquimatosas seudonodulares en vidrio esmerilado, de distribución periférica, presentes en todos los lóbulos pulmonares. No se identifican nódulos sospechosos mayores a 5 mm. Superficies pleurales y pericardio sin alteraciones. Corazón de tamaño normal. Grandes vasos mediastínicos de calibre trayecto normal. No se identifican linfonodos mediastínicos mayores a 5 mm. Espondilosis dorsal. Esqueleto torácico sin lesiones traumáticas ni de aspecto agresivo.
Impresión diagnóstica: Pequeñas opacidades parenquimatosas en vidrio esmerilado que comprometen todos los lóbulos pulmonares, de probable etiología inflamatoria - Infecciosa. Puede corresponder a neumonía por COVID-19 inicial. Controlar.